INFORME DE TC DE TÓRAX
HALLAZGOS: Tráquea y bronquios principales permeables. No se observan focos de condensación pulmonar. Nódulo subsólido de 3 mm en el segmento basal posterior del LID (Imagen 241). Nódulo subsólido de 3 mm en el segmento lingular inferior (Imagen 198). Nódulo en el segmento apicoposterior izquierdo, mide 3 mm (Imagen 60). Pleura y pericardio sin alteraciones evidentes. Corazón de tamaño normal. Grandes vasos mediastinicos de trayecto normal. Ateromatosis aortica. No se identifican linfonodos mediastinicos mayores de 10 mm. Estructura ósea sin lesiones de aspecto infiltrativo.
IMPRESIÓN DIAGNÓSTICA: Ateromatosis aórtica.